Tomografía computada de tórax

Antecedentes:
Neoplasia pulmonar.

Hallazgos:
Tráquea y bronquios permeables. Cambios quirúrgicos de la lobectomía superior izquierda. Bandas parenquimatosas basales bilaterales, posiblemente cicatriciales. No se observan focos de condensación ni nódulos sospechosos. Tenue opacidades centrolobulillares la regiones superiores, que estaba presente en estudio previo. Leves cambios cicatriciales en el segmento posterior del lóbulo superior derecho. No se observa derrame pleural. Aorta torácica de trayecto y calibre normal. Tronco de arteria pulmonar de calibre conservado. Corazón de tamaño normal. Leve cantidad líquido pericárdico. No se observan linfonodos mediastínicos o hiliares aumentados de tamaño. Clips quirúrgicos en la región hiliar izquierda. No se observan lesiones óseas.

Impresión:
Examen sin hallazgos de recidiva o diseminación en el tórax. Signos de bronquiolitis respiratoria.